TOMOGRAFÍA COMPUTADA DE TÓRAX
DESCRIPCIÓN DE HALLAZGOS: Árbol traqueo-bronquial principal permeable. Escasas bronquiectasias en segmento basal medial del lóbulo inferior derecho y en los segmentos basal lateral y basal posterior del lóbulo inferior izquierdo. Atelectasias subsegmentarias bibasales. Tenue engrosamiento septal liso bibasal. Pulmones adecuadamente insuflados, sin imágenes de condensación ni nódulos. Superficies pleurales y pericardio sin alteraciones. Corazón de tamaño normal. Grandes vasos mediastínicos de trayecto y calibre normales. El tronco de la arteria pulmonar mide 21 mm. No se observan linfonodos mediastínicos aumentados de tamaño. Esqueleto torácico sin lesiones.
IMPRESIÓN: Escasas bronquiectasias bilaterales. Engrosamiento septal liso bilateral, que puede estar en contexto de congestivo.